TC DE TÓRAX

HALLAZGOS:
Árbol traqueo bronquial principal permeable, con engrosamiento de las paredes bronquiales. No se observan focos de condensación. Enfisema de predominio paraseptal bilateral, con bulas apicales, sin cambios. No se observa nódulos pulmonares mayores de 4 mm. Superficie pleural y pericardio sin alteraciones. Corazón de tamaño normal. Grandes vasos mediastínicos de trayecto normal. Dilatación de aorta ascendente, mide 40 mm. Ateromatosis aórtica, con extensión a troncos supraaórticos. No se observan linfonodos mediastínicos aumentados de tamaño. Persisten lesiones escleróticas en columna dorsal, costillas y cintura de escapular, sin cambios significativos respecto a estudio anterior. Aplastamiento de cuerpo vertebral T2, sin cambios significativos. Fractura antigua en cuarto arco costal izquierdo.

IMPRESIÓN:
Examen sin variaciones significativas.